Tomografía computada de tórax
Antecedentes: CA esófago distal.
Descripción de hallazgos: Tráquea y bronquios permeables. Tráqueocele pequeño. Parénquima pulmonar sin focos de condensación ni nódulos sospechosos. No se observa derrame pleural Grandes vasos del mediastino de trayecto y calibre conservado. Aterosclerosis aórtica. Corazón de tamaño normal. En el esófago distal se observa engrosamiento parietal irregular y asimétrico que alcanza la región adyacente a la unión gastroesofágica, de hasta 10 mm de grosor, con pared de contorno bien delimitado, asociado a un pequeño ganglio periesofágico no mayor de 8 mm. No se observan adenopatías mediastínicas o hiliares. No hay evidencia de compromiso de órganos adyacentes. Importante escoliosis dorso lumbar.
Impresión: Engrosamiento parietal del esófago distal, de aspecto neoplásico. Pequeña adenopatía periesofágica.